Tomografía computada de tórax

Hallazgos:
Vía aérea central permeable. Parénquima pulmonar adecuadamente insuflado, escasas opacidades hipo ventilatorias en la región basal posterior, que se revierten al adquirir en prono. No observo nódulos o masas pulmonares sospechosos. Corazón de tamaño normal, grandes vasos mediastínicos de calibre conservado, como variante la arteria vertebral izquierda nace directamente desde el arco aórtico. No observo adenopatías mediastínicas. No hay derrame ni engrosamiento en la pleura, ni el pericardio. Incidentalmente se observa aumento difuso del tamaño del tiroides, nodular. No se aprecia lesión ósea destructiva. Leve calcificación del arco aórtico.

Impresión:
Bocio difuso nodular. Leve calcificación ateromatosa aórtica.